Tomografía computada de tórax
Descripción de hallazgos: Árbol traqueo-bronquial principal permeable. No se observa imágenes de condensación ni nódulos pulmonares sospechosos. Superficies pleurales y pericardio sin alteraciones. No se observa neumotórax. Corazón de tamaño normal. Ateromatosis coronaria. Calcificación del anillo mitral. Grandes vasos coronarios de calibre conservado. Placa calcificada en la bifurcación del tronco braquio-cefálico. No se observan adenopatías mediastínicas ni hiliares, leve aumento de tamaño de los linfonodos axilares izquierdos. Fracturas no desplazadas del cuarto al séptimo arcos costales anteriores izquierdos, levemente anguladas. Fracturas no desplazadas de la cortical interna del 3° al 5° arcos costales anteriores derechos, casi a nivel de la unión costocondral. Marcado aumento de la atenuación mal delimitado del tejido mamario izquierdo, y de los planos subcutáneo y cutáneo, sin identificarse colecciones líquidas ni compromiso del plano muscular pectoral subyacente. También hay leve aumento de densidad del tejido adiposo subcutáneo preesternal alto. Pequeña hernia hiatal por deslizamiento.
Impresión: Signos de contusión mamaria izquierda. Ateromatosis coronaria. Pequeña hernia hiatal.